Hallazgos:
Vía aérea central permeable. No se observan focos de condensación. Atelectasia del lóbulo medio y subsegmentarias bibasales. No se observan nódulos mayores de 5 mm evidentes. Engrosamiento nodular de la pleura parietal bilateral, mayor a derecha, asociado a moderado derrame pleural bilateral, mayor derecha. Corazón de tamaño normal. Moderado derrame pericárdico. Grandes vasos mediastínicos de calibre normal, desplazados hacia posterior. Masa de aspecto neoplásico en el mediastino anterior, que desplazada hacia posterior las estructuras mediastínicas sin estenosar, de contornos lobulados y que capta de forma heterogénea el contraste con algunas áreas quísticas. Mide aproximadamente 18 x 12,8 x 7 cm de los ejes cefalocaudal, transverso y anteroposterior respectivamente. Se asocian a numerosas adenopatías cervicales de la 16 mm, supraclaviculares hasta 12 mm, en todos los grupos mediastínicos la de mayor tamaño infracarinal de 21 mm, hiliares bilaterales de hasta 12 mm, paracardíacas de hasta 24 mm, axilares de hasta 17 mm, retropectorales de hasta 13 mm y mamarias internas hasta 8 mm, algunas de centro hipodenso. Tiroides de tamaño normal, con pequeño nódulo hipodenso de 5 mm a izquierda. No se observa lesiones óseas destructivas.

Impresión:
Masa hipodensa heterogenea en el mediastino anterior, asociado a múltiples adenopatías cervicales, supraclaviculares, mediastínicas, hiliares, paracardíacas, retropectorales y mamarias internas asociado a engrosamiento nodular de la pleura parietal bilateral, mayor a derecha, asociado a moderado derrame pleural bilateral. Estos hallazgos impresionan estar en contexto linfoproliferativo. Moderado derrame pericárdico. Atelectasia lóbulo medio. Pequeño nódulo tiroideo izquierdo.